Informe de TC de tórax
Hallazgos: Árbol tráqueo-bronquial principal permeable. Engrosamiento bronquial bilateral. Foco de condensación periféricos del lóbulo medio, língula, y de los segmentos basales posterior y lateral de ambos lóbulos inferiores. Opacidades en vidrio esmerilado peribronquiales en el pulmón derecho y en relación a la condensación del lóbulo medio. Tenue patrón de vidrio esmerilado bilateral de distribución parcheada que se confunde con el resto de las alteraciones descritas y puede estar en el contexto de una enfermedad intersticial asociada al tabaco (DIP). Algunos nódulos con densidad en vidrio esmerilado, centroloblillares, en ambas bases. Mínimo derrame pleural bilateral, algo mayor a derecha. Linfonodos mediastínicos levemente aumentados de tamaño. Grandes vasos mediastínicos de trayecto normal. Aumento de calibre del tronco de la arteria pulmonar que mide 32 mm de diámetro. Calcificaciones parietales aórticas. Corazón de tamaño normal, sin derrame pericárdico.
Impresión: Condensaciones bilaterales que en el contexto clínico adecuado son compatibles con neumonía. Leve derrame pleural bilateral sin signos de complicación. Aumento del calibre del tronco de la arteria pulmonar que puede corresponder a hipertensión pulmonar. Por seguridad se sugiere control con Rx hasta resolución.